Informe de TC de tórax
Antecedentes: TBC antigua. Tos y disnea.
Hallazgos: Vía aérea permeable. Atelectasia cicatricial parcial del lóbulo superior izquierdo asociado a bronquiectasias varicosas. Bandas cicatriciales y granulomas calcificados en el lóbulo superior derecho y segmento superior del lóbulo inferior derecho, asociado a algunos dilataciones bronquiales. No se identifican focos de condensación o nódulos sospechosos. Pequeños nódulos centrolobulillares en el lóbulo inferior izquierdo. No se observan evidentes signos de atrapamiento aéreo. Superficies pleurales normales. Aorta de trayecto y calibre conservado. Placas de calcio en la pared aórtica y el territorio coronario izquierdo. Arteria pulmonar de calibre normal. Corazón normal. Linfonodos mediastínicos e hiliares de tamaño normal. Cambios degenerativos de columna dorsal.
Impresión diagnóstica: Secuelas de TBC bilateral. Pequeños nódulos centrolobulillares en el lóbulo inferior izquierdo que puede corresponder a impactación mucosa o signos de leve bronquiolitis infecciosa.